Informe de TC de tórax
Hallazgos: Tubo traqueal bien situado. Moderado enfisema centro acinar y paraseptal bilateral de predominio apical. Nódulo de 5 mm en el lóbulo medio (imagen 307, sin cambios). Leve dilatación bronquial en el lóbulo medio, asociado a algunas opacidades lineales, de aspecto cicatricial. Derrame pleural bilateral, mayor a derecha, sin cambios significativos con respecto a estudio previo. Atelectasia subsegmentaria basal derecha, sin cambios. Condensación - atelectasia del lóbulo inferior izquierdo, que impresiona de leve mayor magnitud que en estudio previo. Persiste ocupación bronquial del segmento basal posterior por secreciones. Grandes vasos mediastínicos de calibre y trayecto conservado. Placas calcificadas aórticas y de arterias coronarias. Corazón de tamaño normal. Catéter venoso central derecho con extremo distal en vena cava superior. Linfonodos mediastínicos de tamaño normal. Tiroides de estructura heterogénea, sin cambios. Esqueleto torácico sin lesiones óseas infiltrativas, evidentes.
Impresión: Condensación-atelectasia del lóbulo inferior izquierdo, de leve mayor magnitud que en estudio previo. Atelectasia subsegmentaria basal derecha sin cambios. Derrame pleural bilateral, sin cambios significativos. Enfisema pulmonar. Resto del estudio sin cambios.